Hallazgos:
Tráquea y bronquios principales permeables. Aumento del diámetro AP de la tráquea. Enfisema severo centrilobular y para septal difuso de predominio en lóbulos superiores, de similar característica que estudio previo. Opacidad alargada de 15 x 5 mm en el lóbulo superior derecho (imagen 94) no presente en estudio previo. Han desaparecido nódulos del segmento posterior y anterior del LSD, y persiste sin cambios nódulo solido del segmento anterior del LSI (Imagen 74), mide 3 mm. Opacidad nodular focal del LSI ha disminuido de tamaño a 10 mm (imagen 74). Atelectasia subsegmentaria lingular inferior. No se observa derrame pleural. No se observa linfonodos mediastínicos ni hiliares mayores de 10 mm. Grandes vasos mediastínicos de trayecto y calibre normal. Ateromatosis aórtica y de vasos supraaórticos. Corazón de tamaño normal. Calcificación de arterias coronarias.

Impresión diagnóstica:
Disminución de tamaño de nódulo del LSI, lo que sugiere naturaleza inflamatoria. Nueva opacidad focal en el lóbulo superior derecho, posiblemente inflamatoria. Enfisema severo.